Hallazgos: Tráquea y bronquios principales permeables. Han aparecido algunas opacidades parcheadas en vidrio esmerilado en la periferia del segmento superior y basal posterior del LID. No se observan imágenes de condensación. Leve aumento de tamaño y cavitación del nódulo sólido del segmento basal lateral del LI izquierdo (Imagen 188) mide 7 mm (antes de 5 mm). El resto de los nódulos pulmonares bilaterales se encuentran estables en tamaño. No han aparecido nuevos nódulos de aspecto sospechoso. Opacidad peribronquial en vidrio esmerilado, mal delimitada, en el lóbulo inferior izquierdo que mide aproximadamente 12 mm, sin variación significativa (imagen 173). Superficies pleurales sin alteraciones. Corazón de tamaño normal, no se identifica derrame pericárdico. Grandes vasos mediastínicos de calibre y trayecto conservado. Estenosis del tronco venoso braquiocefalico izquierdo y de la vena yugular interna izquierda, con signos de trombosis crónica. No se observa linfonodos mediastínicos aumentados de tamaño. Linfonodo epipericárdico derecho de 7 mm, sin cambios. Tiroides aumentada de tamaño con nódulos bilaterales hipodensos, heterogéneos, de hasta 18 mm, algunos de ellos con calcificaciones, sin cambios. Pequeñas calcificaciones mamarias izquierdas. No se identifica lesiones óseas de aspecto agresivo.
Impresión: Aparición de opacidades parcheadas en vidrio esmerilado en el lóbulo inferior derecho, posiblemente de origen inflamatorio/infeccioso. Leve aumento de tamaño y cavitación de nódulo pulmonar del lóbulo inferior izquierdo. Resto del estudio sin hallazgos significativos que consignar.